Hallazgos:
Árbol traqueo-bronquial principal permeable, con leve engrosamiento de las paredes bronquiales y algunos fenómenos de impactación mucosa periféricos. Las opacidades en banda y en vidrio esmerilado perihiliares y las escasas bronquiolectasias de los lóbulos superiores, no han variado significativamente. Se han resuelto las imágenes de condensación del segmento superior del lóbulo inferior derecho. Persisten algunas opacidades en vidrio esmerilado periféricas en el mismo lóbulo, con aparición otras de similar aspecto en la periferia del segmento superior del LII. Estabilidad en el número de nódulos pulmonares sólidos bilaterales de distribución al azar, con aumento de tamaño de algunos de ellos. A modo de ejemplo, el nódulo del segmento anterior del LSD mide actualmente 7 mm (previamente 4 mm, imagen 110) y un nódulo del segmento apicoposterior de lóbulo superior izquierdo aumentó de 2 a 4 mm (imagen 87). No se observa derrame pleural ni pericárdico. Corazón de tamaño normal. Grandes vasos mediastínicos de trayecto y calibre conservados. No han aparecido linfonodos mediastínicos, hiliares ni supraclaviculares aumentados de tamaño. El tejido con densidad de partes blandas del mediastino anterior y adyacente al pericardio, ha disminuido levemente su tamaño. Mide aproximadamente 51 x 11 x 37 mm, en sus diámetros transverso, anteroposterior y longitudinal respectivamente (previamente 53 x 11 x 47 mm), no determina efecto de masa, tampoco desplaza ni invade las estructuras adyacentes y presenta algunas calcificaciones lineales periféricas. Esqueleto torácico sin lesiones traumáticas ni infiltrativas evidentes. Reservorio de quimioterapia pectoral derecho, cuyo catéter ubica su extremo distal en la vena cava superior.

Impresión:
Tejido de partes blandas mediastínico anterior, de leve menor tamaño. Nódulos pulmonares bilaterales, de naturaleza indeterminada, de igual número y algunos de leve mayor tamaño. Resolución de las imágenes de condensación del LID, con aparición de algunos focos en vidrio esmerilado en lóbulos inferiores, de aspecto inflamatorio. Cambios post actínicos pulmonares bilaterales, sin variaciones.